Descripción de hallazgos: Árbol traqueo-bronquial principal permeable, con secreciones en tráquea y bronquio fuente derecho. Enfisema centrolobulillar sustancial y paraseptal leve de predominio en lóbulos superiores. En la língula ha aparecido una masa sólida espiculada de aspecto neoplásico de 33 x 24 mm en sus diámetros trasversos principales por 29,5 mm cefalocaudal. La lesión descrita se margina parcialmente por vidrio esmerilado y determina amputación de los bronquios y compromiso de las vasculares que llegan a la lesión. Contenido endobronquial, nódulos centrolobulillares en vidrio esmerilado en la língula y engrosamiento septal, distales a la lesión descrita. Nódulo de 4 mm en el segmento apicoposterior del lóbulo superior izquierdo (imagen 65). Superficies pleurales y pericardio sin alteraciones. Corazón de tamaño normal. Calcificaciones en arterias coronarias y stents vasculares. Grandes vasos mediastínicos de trayecto y calibre conservado. Extensa ateromatosis mixta aórtica, con numerosas placas hipodensas y algunas ulceradas en aorta descendente. No se asocian cambios inflamatorios de los tejidos periaórticos, derrame pleural ni pericárdico. Pequeñas adenopatías hiliares izquierdas de hasta 10 mm. El resto de los linfonodos mediastínicos menores de 10mm. Aplastamiento en cuña, rasgo de fractura y compromiso mixto lítico y esclerótico de vértebra T7, que no estaba presente en estudio previo. Alineamiento del muro posterior conservado. Primer arco costal izquierdo hipoplásico. Secuelas de fracturas costales izquierdas. Pequeños defectos diafragmáticos posteriores bilaterales, no complicados. Aumento de tamaño de glándula tiroides con pequeño nódulo derecho hipodenso.
Impresión: Masa neoplásica lingular con compromiso broncovascular, que impresiona como primario pulmonar. Fractura de un cuerpo vertebral dorsal, pudiera ser secundaria. Eventualmente caracterizar con RM. Pequeñas adenopatías hiliares izquierdas. Moderado enfisema pulmonar. Pequeño nódulo pulmonar del lóbulo superior izquierdo, de naturaleza indeterminada. Ateromatosis aortocoronaria. Nódulo tiroideo derecho.